Hallazgos: Se logra adecuado contraste a nivel de arteria pulmonar y sus ramas segmentarias. No se identifican defectos de llene endoluminales compatibles con trombos. Arteria pulmonar de calibre normal, mide hasta 19 mm de diámetro maximo. La relación ventrículo derecho - ventrículo izquierdo es menor a 1 y no se observa desviación del tabique interventricular hacia la izquierda. Aorta toráxica, troncos arteriales supra aórticos, de calibre normales y permeables. Corazón aumentado de tamaño, sin derrame pericardico. Árbol tráqueo-bronquial principal de calibre normal y permeable. Atelectasia completa de lóbulo superior derecho con bronquio fuente permeable. Pequeño derrame pleural bilateral. No se visualiza neumotórax. No se observan linfonodos mediastínicos mayores a 10 mm.
Impresión: Examen negativo para TEP. Atelectasia lobar superior derecha. Derrame pleural bilateral. Cardiomegalia.